Tomografía computada de tórax
Hallazgos: Árbol tráqueo-bronquial principal permeable. Grandes vasos mediastínicos de trayecto y calibre normal. Ateromatosis cálcica aórtica. Pulmones bien insuflados, sin imágenes de condensación. Dos nódulos de 4 mm en el segmento apicoposterior del LSI. No se observa derrame pleural. No se observa linfonodos mediastínicos aumentados de tamaño. Corazón de tamaño normal. Calcificación de 2mm en mama izquierda, que se sugiere evaluar en forma dirigida.
Impresión: Nodulos pulmonares de naturaleza indeterminada. Ateromatosis aórtica.